Tomografía computada de tórax
Antecedentes clínicos: Tumor hepático, búsqueda de foco infeccioso versus diseminación.
Hallazgos: Vía aérea principal permeable con algunas secreciones en tráquea y carina. No se observa condensaciones ni nódulos pulmonares sospechosos. Tampoco se observa derrame pleural. Grandes vasos mediastínicos permeables y de calibre normal, con extensas placas de ateroma parcialmente calcificadas parietales aórticas. Corazón de tamaño normal. No se observa derrame pericárdico. Calcificaciones en arterias coronarias. No se observa adenopatías. Pequeños nódulos hipodensos tiroideos bilaterales. Esqueleto torácico sin lesiones infiltrativas.
Impresión: Ateromatosis aortocoronaria. Pequeños nódulos tiroideos.